TC de tórax
Hallazgos: Tubo endotraqueal con su extremo distal aproximadamente a 32 mm de la carina. Arbol traqueobronquial principal permeable. A nivel del bronquio fuente derecho se aprecia en su porción declive una imagen hipodensa que impresiona corresponder a mucosidad. Catéter venoso central ingresando por vena yugular interna derecha y con su extremo distal a nivel de la aurícula derecha. Sonda enteral con su extremo distal infradiafragmático. Pulmones parcialmente insuflados. Persisten atelectasias bibasales y en el segmento posterior del lóbulo superior derecho, con bronquios permeables, actualmente de mayor tamaño en comparación con examen previo, asociados a moderado derrame pleural a derecha y leve derrame pleural a izquierda, no loculados. Persiste atelectasia subsegmentaria del segmento lingular, sin cambios respecto a examen previo. Corazón de tamaño aumentado. Pericardio sin alteraciones. Grandes vasos mediastínicos de trayecto y calibre normales. No se observan linfonodos mediastínicos aumentados de tamaño. Esqueleto torácico sin alteraciones.
Impresión diagnóstica: Atelectasias pasivas bibasales, en el segmento posterior del lóbulo superior derecho y lingular, que impresionan de mayor tamaño que en examen previo. Leve aumento del derrame pleural bilateral.